Hallazgos:
Examen limitado por espiración y por artefacto de movimiento respiratorio de la paciente. Bronquios para los segmentos basales del lóbulo inferior izquierdo presentan contenido hipodenso. Tráquea y resto de bronquios principales permeables. Ambos lóbulos inferiores disminuidos de volumen. No se observa focos de condensación. Opacidad pulmonar focal de 8 mm en el segmento superior del lóbulo inferior derecho (Imagen 138), no visualizada en estudio previo. No se identifica nódulo de 8 mm en el lóbulo inferior izquierdo, descrito en estudio previo. No se observa derrame pleural. Mínimo derrame pericárdico. Corazón aumentado de tamaño. Aumento de calibre del tronco de la arteria pulmonar y sus ramas principales. El tronco de la arteria pulmonar mide 34 mm de calibre. Resto de vasos mediastínicos de calibre y trayecto conservado. Ateromatosis aórtica. No se identifica linfonodos mediastínicos e hiliares mayores a 10 mm. No se identifica lesiones óseas destructivas. Secuelas de fracturas costales izquierdas. Leve anterolistesis de T2 sobre T3. Calcificación de 14 mm en lóbulo tiroideo derecho.

Impresión:
Opacidad pulmonar focal del lóbulo inferior derecho, no visible en estudio previo. Se sugiere controlar en 3 meses. No se identifica nódulo pulmonar del lóbulo inferior izquierdo, visualizado en estudio previo. Aumento de calibre del tronco de la arteria pulmonar, lo cual puede estar en contexto de hipertensión pulmonar. Ateromatosis aórtica. Calcificación en lóbulo tiroideo derecho.